Tomografía computada de tórax

Descripción de hallazgos:
Árbol traqueobronquial principal permeable. Pulmones adecuadamente insuflados, no se observa foco de condensación. Pequeños nódulos pulmonares sólidos bilaterales (imágenes 245, 260, 279, 317), que ya se visualizaban en el estudio anterior y no presentan variaciones, el mayor de ellos mide 4 mm ubicado en el segmento basal posterior del LID. Superficie pleural sin alteraciones. Grandes vasos mediastínicos de trayecto y calibre conservados, el tronco de la arteria pulmonar mide 25 mm. Circulación colateral en el mediastino secundario a estenosis crónica de la vena braquiocefálica izquierda. Corazón de tamaño normal. En el mediastino superior se observa una imagen de partes blandas con áreas heterogéneas de su espesor que corresponde al timo. Adyacente al tronco arterial braquiocefálico derecho se observa una imagen nodular mejor definida, homogénea, de 12 mm de diámetro que estaba presente previamente y no presenta cambios de tamaño. Se ha resuelto el engrosamiento de partes blandas que se observaba adyacente a la aorta ascendente y el cayado aórtico, y que correspondía a la masa presente en estudios previos. No han aparecido nódulos o masas en el mediastino anterior. No se observan linfonodos mediastínicos aumentados de tamaño. Esqueleto torácico sin lesiones de aspecto traumático ni sustitutivo.

Impresión:
Resolución del engrosamiento de partes blandas adyacente a la aorta. Pequeña imagen nodular mejor definida adyacente al tronco arterial braquiocefálico derecho, sin variaciones, que corresponde a una lesión residual o parte del tejido tímico. Restos del timo de morfología normal. Pequeños nódulos pulmonares bilaterales, estables.